Informe de TC de tórax
Hallazgos: En mediastino medio se identifica tejido de partes blandas con calcificaciones finas que genera estenosis de los bronquios lobares y segmentarios, y de ramas de la arteria pulmonar bilaterales, sin cambios significativos en relación a estudios previos. Tráquea y bronquios principales permeables. Bronquiectasias cilíndricas lingulares, sin cambios. Pulmones sin focos de condensación. Finas atelectasias subsegmentarias bilaterales. Nódulo en lóbulo superior derecho de 7 mm, sin cambios (imagen 69). Nódulos pulmonares bilaterales, algunos calcificados, todos menores de 5 mm, sin cambios. Pleura sin alteraciones. Leve aumento de líquido pericárdico en recesos superiores. Corazón de tamaño normal. Tronco de la arteria pulmonar dilatado, mide 35 mm, sin cambios. No se identifican imágenes de trombosis en arteria pulmonar ni en sus ramas principales. Aorta de calibre normal. Linfonodos mediastínicos e hiliares menores a 10 mm. No se identifican lesiones óseas destructivas. Quiste de 6 mm en segmento II hepático sin cambios.
Impresión: Signos de mediastinitis e hileitis fibrosante, sin cambios significativos. Nódulos pulmonares bilaterales y aumento de calibre del tronco de la arteria pulmonar que puede traducir hipertensión pulmonar, sin cambios.